Tomografía computada de tórax

Descripción de hallazgos:
Vía aérea central principal permeable. Escasas secreciones en tráquea. Numerosos focos de condensación y algunos en vidrio esmerilado bilaterales en todos los lóbulos pulmonares, con cierto predominio periférico y posterior hacia las bases pulmonares. También se aprecian focos peribronquiales, algo mayores en lóbulos superiores. Algunas bandas parenquimatosas hacia las bases pulmonares, asociadas a disminución de volumen. Corazón de tamaño normal. Pericardio fino, sin derrame. No se aprecia derrame pleural. Grandes vasos mediastínicos de calibre conservado. Tronco de la arteria pulmonar de 23 mm. Adenopatías paratraqueales superiores bilaterales e hiliares derechas de 10mm, posiblemente reactivas. Pequeña hernia hiatal por deslizamiento. Disminución difusa de la densidad hepática y pequeña calcificación con aspecto de granuloma.

Impresión diagnóstica:
Hallazgos altamente sugerentes de neumonía Covid 19. Hernia hiatal. Esteatosis hepática.